INFORME DE TC DE TÓRAX

HALLAZGOS:
Árbol traqueo-bronquial principal permeable. Leve engrosamiento parietal bronquial difuso. No se observan focos de condensación. Persisten sin cambios significativos los pequeños nódulos sólidos y subsólidos pulmonares derechos conocidos. No han aparecido otros nódulos pulmonares. Enfisema paraseptal sustancial y centrolobulillar moderado, sin cambios significativos. Material de sutura en el pulmón derecho. No se observa derrame pleural ni neumotórax. Corazón de tamaño normal. Superficie pericárdica sin alteraciones. Stent coronario derecho. Grandes vasos mediastínicos de trayecto normal. Ateromatosis parcialmente calcificada aórtica. No se observan linfonodos mediastínicos ni axilares mayores a 10 mm. Esqueleto torácico sin lesiones óseas traumáticas ni infiltrativas evidentes. Cambios degenerativos en la columna dorsal. Reservorio de quimioterapia pectoral derecho con extremo distal del catéter en vena cava superior. Pequeño nódulo tiroideo izquierdo, sin cambios.

IMPRESIÓN:
Estabilidad en los pequeños nódulos pulmonares derechos conocidos. Resto del estudio sin variaciones significativas.